Informe de TC de tórax

Descripción de hallazgos:
Árbol traqueo-bronquial principal permeable. Moderado enfisema centrolobulillar en lóbulos superiores. No se observa imágenes de condensación ni nódulos sospechosos. Atelectasias lineales en el lóbulo inferior derecho. No se observa derrame pleural ni pericárdico. Corazón de tamaño normal. Grandes vasos mediastínicos de trayecto y calibre normales. Ateromatosis calcificada aortocoronaria. No se observan linfonodos mediastínicos aumentados de tamaño. Esqueleto torácico sin lesiones traumáticas ni infiltrativas. Reservorio de quimioterapia con extremo distal de catéter insinuado en vena cava superior.

Impresión:
Examen sin evidencia de diseminación torácica. Moderado enfisema pulmonar. Ateromatosis calcificada aortocoronaria.